Tomografía computada de tórax

Antecedentes clínicos de tos crónica. Ca de lengua operado. TBC tratada. EPD basal. Se dispone tomografía computada previa del 25 de abril del 2012 para comparar. Hallazgos. Tráquea y bronquios permeables. Secreciones traqueales. Atelectasia de ambos lóbulos superiores asociado a bronquiectasias, sin variación. Compromiso reticular bibasal que evidencia leve progresión respecto del control tomográfico previo. No se han agregado lesiones nodulares pulmonares ni áreas de condensación. No hay evidencias e derrame pleural. Corazón de tamaño normal. Arteria pulmonar de calibre conservado, que mide 26 mm. Aorta de calibre normal, elongada. Vena cava superior permeable. Troncos vasculares supraaórticos elongados. No se han agregado adenopatías en mediastino. No se han agregado lesiones óseas destructivas. Se ha instalado tubo de gastrostomía.

Impresión diagnóstica:
Leve progresión de enfermedad pulmonar intersticial bibasal fibrosante respecto del control tomográfico previo, con caracteristicas sugerentes de NSIP. Atelectasia cicatricial en ambos lobulos superiores, sin cambios.